TOMOGRAFÍA COMPUTADA DE TÓRAX
DESCRIPCIÓN DE HALLAZGOS: Vía aérea principal permeable. No se observa focos de condensación ni nódulos mayores de 4 mm. Micronódulos subpleurales en el lóbulo superior derecho, inespecíficos, sin cambios. Pequeños nódulos calcificados en el lóbulo inferior derecho y subpleural basal izquierdo, benignos. No se identifica nódulos mayores de 4 mm. No se observa derrame pleural. Superficies pleurales lisas. Grandes vasos mediastínicos permeables y de calibre conservado. Arteria subclavia derecha aberrante, como variante anatómica. Placas de ateroma parcialmente calcificadas parietales aórticas. Corazón de tamaño normal. Calcificaciones en arterias coronarias. No se identifica adenopatías mediastínicas, hiliares ni axilares según criterio de tamaño. Linfonodo parcialmente calcificado paraaórtico. Reservorio pectoral derecho con catéter con extremo distal en vena cava superior. No se observa lesiones óseas destructivas.
IMPRESIÓN: Ateromatosis aortocoronaria.